HALLAZGOS: Atelectasia completa del lóbulo medio. En la región central, impresiona existir una masa infiltrativa que se confunde con la atelectasia descrita y que se extiende hasta la región hiliar rodeando las estructuras broncovasculares, en particular el bronquio intermediario y bronquio principal derecho. Se extiende también a parte el lóbulo superior el cual se observa condensado y atelectásico principalmente en el segmento anterior y posterior. Engrosamiento bronquial, septal irregular y nodular en ápice derecho, compatible con linfangitis carcinomatosa. También se observa moderado engrosamiento peribronquial en el lóbulo inferior derecho. Incontables nódulos pulmonares bilaterales heterogéneos con distribución al azar, que miden entre 2 y 7 mm Leve derrame pleural derecho. Corazón de tamaño normal. Pericardio sin alteraciones. Aorta de calibre y trayecto normal con ateromatosis calcificada en su arco. No se observan linfonodos mediastínicos aumentados de tamaño. Adyacente el lóbulo tiroideo izquierdo hacia inferior se observa una lesión ovoidea de densidad en rango líquido que mide 20 mm Lesión esclerótica parcialmente definida en el aspecto anterior del cuerpo vertebral T10 y otra lesión lítica esclerótica en T9. Algunos focos escleróticos costales.
IMPRESIÓN DIAGNÓSTICA: Masa pulmonar derecha y infiltrativa, de aspecto neoplásico, signos de extensión de la región central hiliar derecha. Atelectasia del lóbulo medio y parcial del lóbulo superior derecho. Nódulos pulmonares bilaterales compatibles con metástasis. Engrosamiento intersticial y septal apical derecho compatible con linfangitis carcinomatosa. Derrame pleural derecho leve. Lesiones óseas líticas y escleróticas de aspecto metastásico.